TC de tórax
Hallazgos: No ha variado la imagen de válvula bien posicionada en situación aórtica. No se observan colecciones perivalvulares. Discreto crecimiento de la calcificación mitroaórtica, mide actualmente 14 mm de diámetro mayor (12 mm en examen previo). Origen de arterias coronarias de aspecto normal. Prótesis de recambio de la aorta ascendente de paredes densas, con persistencia del trombo parietal sin elementos móviles, el cual presenta disminución de su densidad, sin cambios significativos en su morfología y extensión. No se observan nuevas alteraciones parietales. Arco aórtico de calibre normal con placa de ateroma sin variaciones significativas. Troncos supraaórticos permeables. Aorta descendente de calibre normal sin alteraciones parietales relevantes. Corazón de tamaño conservado. Electrodos epipericárdicos. No hay derrame pleural ni pericárdico. Tráquea y bronquios principales permeables. Pulmones sin focos de condensación, con mínima alteración intersticial de distribución periférica sin variación. No se observan nódulos mayores de 4 mm. Alambres de esternorrafía centrales y continuos. Las imágenes de abdomen superior no muestran alteraciones significativas.
Impresión: Control de trombo periférico organizado en la prótesis de la aorta ascendente, sin variación de su extensión ni morfología. Resto del examen sin variaciones significativas a consignar.